TOMOGRAFÍA COMPUTADA DE TÓRAX
HALLAZGOS: Traquea y bronquios principales permeables, de calibre normal. Parénquima pulmonar de estructura normal, sin focos de condensación ni nódulos pulmonares mayores a 3 mm. No se observa derrame pleural. Grande vasos mediastínicos sin alteraciones. Corazón de tamaño normal. Pericardio sin alteraciones. Linfonodos mediastínicos, hiliares y parietales normales. Esqueleto torácico sin lesiones.
IMPRESIÓN: Examen sin hallazgos de significado patológico.